TC DE TÓRAX

ANTECEDENTES CLÍNICOS:
Obs. Encefalitis inmunomediada, sospecha de tumor primario.

HALLAZGOS:
Vía aérea principal permeable. No se observa focos de condensación ni nódulos pulmonares sospechosos. No se observa derrame pleural. Superficie pleural lisa. Grandes vasos mediastínicos permeables y de calibre conservado. Corazón de tamaño normal. No se observa derrame pericárdico. No se identifica adenopatías mediastínicas, hiliares ni axilares. Esqueleto torácico sin lesiones destructivas.

IMPRESIÓN:
Sin hallazgos patológicos.